HALLAZGOS:
Árbol traqueobronquial principal permeable. Escasas secreciones mucosas traqueales. Leve engrosamiento difuso de la vía aérea periférica. No se observan focos de condensación. Enfisema pulmonar centrolobulillar bilateral confluente, con mayor compromiso de los lóbulos superiores y algunas zonas de distorsión de la arquitectura y enfisema paraseptal leve. Nódulo pulmonar sólido de 6 mm de segmento apical del LSD (imagen 43), otro de 6 mm en el segmento superior del LID (imagen 138). Nódulo sólido de 3 mm en el segmento ápico posterior del LSI (imagen 46), otro de 4 mm (imagen 71) y otros dos nódulos de 4 mm en el mismo segmento (imagen 129 y 134), los cuales presentan una pequeña área de menor densidad central. Nódulo de 3 mm en el segmento superior del LII (imagen 143). Nódulo pulmonar calcificado de 3 mm en el segmento basal anterior del LID (imagen 204), de carácter benigno. Leve engrosamiento pleuroparenquimatoso apical bilateral. Sin evidencia de derrame pleural. Grandes vasos mediastínicos de trayecto y calibre habitual. Ateromatosis cálcica y no cálcica aórtica. Corazón de tamaño normal, sin derrame pericárdico. Adenopatías cervicales izquierdas y supraclaviculares izquierdas con centro hipodenso, de hasta 15 mm. Adenopatías axilares izquierdas de hasta 15 mm. No se observan linfonodos mediastínicos aumentados de tamaño. No se observan lesiones óseas en el esqueleto torácico de aspecto agresivo.

IMPRESIÓN DIAGNÓSTICA:
Adenopatías supraclaviculares, cervicales y axilares izquierdas, compatibles con diseminación secundaria. Pequeños nódulos pulmonares inespecíficos. Enfisema centrolobulillar confluente y paraseptal leve.